Hallazgos: Artefacto de movimiento que limita parcialmente el estudio. Vía aérea principal permeable. Engrosamiento de las paredes bronquiales, con pequeños tapones mucosos. Tenue vidrio esmerilado periférico en el segmento posterior del LSD y superior de LID. No se observa consoldaciones. Leve enfisema paraseptal y trazas de centroacinar. No observo nódulos sospechosos evidentes. Corazón de tamaño normal. Calcificaciones del plano valvular aórtico y coronarias. Grandes vasos mediastínicos de trayecto y calibre normal. Ateromatosis cálcica aórtica y de troncos supraaórticos. No se observa adenopatías mediastínicas. Signos de daño hepático crónico asociados a severa ascitis y esplenomegalia. Nódulo calcificado 13 mm infradiafragmático derecho, de aspecto residual, sin significado patológico actual. No se observa lesiones óseas destructivas. Cambios degenerativos multisegmentarios de la columna vertebral, de predominio cervical. Fractura consolidada del aspecto posterior del 7mo arco costal izquierdo.
Impresión: Tenue vidrio esmerilado periférico aislado de aspecto inflamatorio-infeccioso. Este hallazgo es inespecífico para neumopatía por COVID, por lo que se debe considerar este y otros diagnósticos diferenciales. Leve enfisema pulmonar. Ateromatosis aortocoronaria y de troncos supraaórticos. Calcificaciones de válvula aórtica. Cirrosis hepática con signos de hipertensión portal caracterizados por severa ascitis y esplenomegalia.